Informe de TC de tórax

Hallazgos:
Vía aérea principal permeable. No se observa focos de condensación ni nódulos sospechosos. Dos tenues opacidades nodulares aisladas de densidad en vidrio esmerilado en el segmento apicoposterior izquierdo. Superficie pleural sin alteraciones. Grandes vasos mediastínicos permeables y de calibre normal. Corazón de tamaño normal. Pericardio fino. No se observa linfonodos aumentados de tamaño. Esqueleto torácico sin lesiones óseas de aspecto agresivo. Persiste leve engrosamiento con densidad de partes blandas en relación a la articulación esternoclavicular derecha asociada a algunos cambios degenerativos. Disminución de la densidad hepática.

Impresión:
Pequeñas opacidades nodulares aisladas en lóbulo superior izquierdo, de aspecto inflamatorio-infeccioso. Leve engrosamiento sinovial esternoclavicular derecho sin cambios. Esteatosis hepática.